Tomografía computada de tórax

Descripción de hallazgos:
Árbol tráqueo-bronquial principal permeable. Grandes vasos mediastínicos de trayecto y calibre normal. Adenopatías mediastínicas e hiliares bilaterales. En mediastino se observa compromiso de los grupos paratraqueales superiores e inferiores y subcarinales Las adenopatias hiliares son de contornos mal definidos y se extienden hacia el parenquima pulmonar a traves del intersticio peribroncovascular. Foco de condensación en el segmento superior del lóbulo inferior derecho. Dicho foco conforma un todo continuo con la masa de adenopatias del hilio derecho. En ambos pulmones se observa ademas pequenos focos de condensación de distribución peribroncovascular. Engrosamiento septal periférico y axial asociado a retículo periférico en zonas basales posteriores. No se observa derrame pleural. Corazón de tamaño normal.

Impresión:
Los hallazgos descritos son compatibles con desorden linfoproliferativo con compromiso mediastinico y pulmonar.